Tomografía computada de tórax

Hallazgos:
Tráquea y bronquios principales permeables, de calibre normales. Pulmones adecuadamente insuflados, sin imágenes de condensación ni compromiso intersticial. Nódulo cisural adosado en el campo pulmonar izquierdo, de 8 mm (imagen 64). Corazón y vasos del mediastino de calibre normal, aorta torácica moderadamente elongada. Escasa calcificación en el plano de la válvula aórtica. Las imágenes de abdomen superior muestran imágenes densas en la vesícula sugerentes de litiasis.

Impresión:
Nódulo pulmonar de aspecto indeterminado en el campo izquierdo. Leve esclerosis calcificada en la válvula aórtica. Imágenes sospechosas de colelitiasis.